Informe de TC de tórax
Hallazgos: Examen técnicamente adecuado, con buena opacificación de la arteria pulmonar y sus ramas, pero limitado por artefacto de movimiento hacia ambas bases. Se identifica un dudoso defecto de llene central de la rama arterial para el segmento basal posterior izquierdo en zona de bifurcación, que puede responder un trombo agudo. Tronco de la arteria pulmonar de 26 mm de diámetro. Cámaras cardiacas de tamaño conservado, con relación VD/VI < 1. Grandes vasos mediastínicos sin alteraciones. No se observa linfonodos mediastínicos aumentados de tamaño. Leve derrame pleural laminar bilateral mayor a derecha. Pericardio sin alteraciones. Árbol traqueo-bronquial principal permeable. Pulmones sin imágenes de condensación ni nódulos mayores de 5 mm. Atelectasia subsegmentaria del segmento posterior de lóbulo superior derecho y atelectasias parciales de segmentos basales posteriores de lóbulos inferiores, mayor a derecha. Esqueleto torácico sin lesiones destructivas ni infiltrativas evidentes.
Impresión diagnóstica: Dudosa imagen de tromboembolismo pulmonar de una rama arterial segmentaria basal posterior izquierda , de aspecto agudo y sin signos de sobrecarga ventricular. Atelectasias de segmentos basales posteriores de lóbulos inferiores. Derrame pleural laminar bilateral mayor derecha.